Descripción de hallazgos: Adecuada opacificación de las ramas de la arteria pulmonar hasta sus ramas secundarias. Imagen hipodensa que aumenta el calibre de la rama para el segmento basal lateral del lobulo inferior derecho compatible con trombo. La arteria pulmonar a nivel de su tronco principal de calibre normal, mide 2,2 cms. Árbol tráqueo-bronquial principal permeable. Pulmones bien insuflados, sin sombras de condensación. Leve derrame pleural bilateral mayor a derecha No se observa derrame pericardico. Cavidades cardiacas aumentadas de tamaño. Se observa trombo de la vena cava inferior descrito en examen previo protruir hacia la aurícula derecha No se observa linfonodos mediastínicos aumentados de tamaño.
Impresión diagnóstica: Trombo en la rama para el segmento basal lateral del lobulo inferior derecha. Trombo en auricular derecha Aumento de tamano de cavidades cardiacas. Leve derrame pleural bilateral